Informe de TC de tórax
Hallazgos: Tráquea y bronquios permeables y de calibre normal. Foco de condensación y aumento de atenuación en vidrio esmerilado en el segmento posterior del lóbulo superior derecho, de base pleural. No se observan nódulos pulmonares sospechosos. Pequeños granulomas calcificados bilaterales. Superficies pleurales normales, sin derrame. Grandes vasos mediastínicos de trayecto y calibre conservado. Ateroesclerosis aórtica y de arterias coronarias. Corazón de tamaño normal. Pericardio sin alteraciones. Linfonodos hiliares y mediastínicos de tamaño normal. Fracturas costales derechas de aspecto antiguo.
Impresión: Foco de condensación en el lóbulo superior derecho. Ateroesclerosis aórtica y coronaria.